Tomografía computada de tórax
Hallazgos: Árbol traqueo-bronquial principal permeable. Bronquiectasias cilíndricas en segmento anterior del lóbulo superior derecho y en lóbulo medio. Bronquiectasia quística que depende del bronquio segmentario medial del lóbulo medio, mide 10 mm (imagen 179), con contenido parcialmente calcificado. Opacidades reticulares intralobulillares con bronquiolectasias por tracción, sin paralización, de distribución periférica, se asocia a patrón de atenuación en mosaico por áreas de esmerilado de distribución parcheada. Nódulo subpleural completamente calcificado en el segmento lingular superior (imagen 147), mide 3 mm, benigno. No se identifica otros nódulos. Superficies pleurales y pericardio sin lesiones. No se observa derrame pleural. Corazón de tamaño normal. Ateromatosis cálcica en arteria coronaria. Grandes vasos mediastínicos de trayecto y calibre normales. Ateromatosis cálcica aortica. Adenopatía paratraqueal inferior derecha, mide 11 mm en su eje corto. No se identifica otros linfonodos mediastínicos aumentados de tamaño. Esqueleto torácico sin lesiones traumáticas ni infiltrativas evidentes. Espondilosis dorsal multisegmentarias. Hernia hiatal por deslizamiento.
Impresión: Enfermedad pulmonar difusa, con signos de fibrosis, con patrón inconsistente con UIP, dada la presencia de mosaico y vidrio esmerilado. Considerar proceso inflamatorio sobreagregado o colagenopatía, entre las posibilidades diagnósticas. Bronquiectasias derechas y pequeño broncocele en el lóbulo medio. Pequeña adenopatía paratraqueal inferior derecha, inespecífica. Ateromatosis calcificada aorto-coronaria.. Hernia hiatal.